INFORME DE TC DE TÓRAX

HALLAZGOS:
Árbol tráqueo-bronquial principal permeable. Parénquima pulmonar sin imágenes de condensación. Nódulos calcificados el mayor de 4 mm en los segmentos anterior del LM, posterior del LSD y apical del LSI, benignos. Opacidad en banda lingulares periférica. Corazón de tamaño normal. No se observa derrame pericárdico. Grandes vasos mediastínicos son de trayecto y calibre normales. No se observan linfonodos mediastínicos aumentados de tamaño. No se observa derrame pleural. Disminución difusa de la densidad del parénquima hepático compatible con esteatosis. Esqueleto torácico sin evidencias de lesión ósea destructiva.

IMPRESIÓN DIAGNÓSTICA:
Opacidad lingular de aspecto inespecífico, pudieran ser de origen residual.